Hallazgos: Árbol traqueo-bronquial principal permeable. Atelectasias subsegmentarias pasivas de ambos lóbulos inferiores. Derrame pleural leve bilateral. No se observan foco de condensación. No se observa nódulos sospechosos. Pericardio sin alteraciones. Corazón de tamaño normal. Grandes vasos mediastínicos de trayecto y calibre normales. Como variante anatómica la arteria vertebral izquierda nace directamente desde la aorta. No se observan linfonodos mediastínicos mayores de 10 mm. Esqueleto torácico sin lesiones traumáticas ni infiltrativas evidentes.
Impresión diagnóstica: Derrrame pleural bilateral con atelectasias pasivas bibasales.